Antecedentes clínicos de sepsis de foco indeterminado. Hallazgos. Tráquea y bronquios principales permeables. Bronquiectasia asociado a gruesas bandas fibro retractiles que comprometen ambos lóbulos superiores y segmento superior del lóbulo inferior izquierdo. Retrae ambos hilios pulmonares. Se observa además estenosis bronquial segmentario basal anteromedial del lóbulo inferior izquierdo. Engrosamiento bronquial difuso leve. Mosaico perfusión difuso, determinado por fenómenos de enfermedad la vía aérea pequeña. Foco de condensación y vidrio esmerilado en remanente ventilado el segmento anterior del lóbulo superior izquierdo, contactando con reborde mediastínico. Múltiples nódulos parcialmente calcificados pulmonares bilaterales de hasta 5 mm que probablemente correspondan a granulomas. No se observa derrame pleural. Corazón de tamaño normal. Calcificaciones en arterias coronarias del territorio DA. Escaso líquido pericárdico, sin engrosamiento ni derrame pericárdico evidente. Arteria pulmonar de 24 mm. Aorta de calibre normal, con placas de ateroma calcificadas en las paredes. Dilatación de arterias bronquiales bilaterales de 3 mm, con origen en aorta descendente proximal. Leve dilatación y elongación de algunas arterias intercostales bilaterales. Pequeña hernia del hiato por deslizamiento. No se identifican adenopatías en mediastino. Nódulos tiroideos bilaterales, de hasta 18 mm a izquierda, este último de aspecto sólido. No se identifican lesiones óseas destructivas.

Impresión:
Foco de condensación en el lóbulo superior izquierdo de aspecto inflamatorio, que probablemente corresponda a neumonía de acuerdo a antecedentes clínicos. Gruesa bandas fibro retractiles asociado a bronquiectasias pulmonares bilaterales de aspecto cicatricial. Signos de bronquiolitis constrictiva. Ateromatosis aortocoronaria. Leve dilatación de arterias bronquiales e intercostales. Pequeña hernia hiatal. Tiroides multinodular.